TC de tórax
Hallazgos: Dilatación de la raíz aórtica con atenuación de la unión sinotubular. En la región subvalvular del tracto de salida del VI se observa imagen de pseudoaneurisma de 17 mm con cuello de aproximadamente 10 mm. improntando la pared de la aurícula izquierda. A nivel de la aorta descendente se observa área de estenosis focal inmediatamente distal a la emergencia de la arteria subclavia izquierda. Leve dilatación postestenótica de la aorta descendente. Se observan algunas placas de ateroma calcificado en aorta ascendente, istmo y arteria subclavia izquierda. Medidas de la aorta: SEGMENTO MEDIDA (mm) Anillo valvular aórtico 29 Porción sinusal 43 Unión sinotubular 36 Aorta ascendente proximal 31 Aorta descendente preestenosis a nivel de la emergencia de arteria subclavia izquierda 22 Aorta descendente en sitio de estenosis 16 Aorta descendente 2 cm postestenosis 29 Drenaje venoso anómalo parcial con drenaje de la vena pulmonar superior izquierda en tronco venoso braquiocefálico. Pequeña rama de circulación arterial pleuroparietal izquierda. Árbol traqueo-bronquial principal permeable. Pulmones bien insuflados, sin imágenes de condensación. Se observa leve dilatación del tronco de la arteria pulmonar de hasta 33 mm. Pequeña banda atelectásica subsegmentaria en segmento lingular. Nódulo pulmonar de 3 mm en segmento apicoposterior. Nódulo de 4 mm en segmento basal anteromedial izquierdo y Nódulo de 5 mm en segmento basal posterior derecho. No se observan linfonodos mediastínicos aumentados de tamaño. Corazón de tamaño normal. Superficies pleurales y pericardio sin alteraciones. Cambios postquirúrgicos esternales con elementos de sutura de estereotomía indemnes. No hay contacto directo de estructuras cardiovasculares mayores del mediastino a pared posterior del esternón, existe un plano de clivaje adiposo. Pequeños nódulos tiroídeos que se sugiere evaluar con ultrasonido. Cálculo calcificado en vesícula biliar, asociado a engrosamiento focal en fondo vesicular.
Impresión: Coartación aortica con estenosis de menos del 50%, sin colaterales. Dilatación de la raíz aórtica de predominio sinusal. Pequeño pseudoaneurisma subvalvular. Drenaje venoso pulmonar anómalo parcial (LSI). Dilatación del tronco de la arteria pulmonar probablemente en contexto de hipertensión pulmonar. Nódulos pulmonares de naturaleza indeterminada, se sugiere controlar. Pequeños nódulos tiroídeos que se sugiere evaluar con ultrasonido. Colelitiasis con engrosamiento focal en fondo vesicular que se sugiere estudiar con ecografía.